TOMOGRAFÍA COMPUTADA DE TÓRAX
HALLAZGOS: Árbol traqueobronquial principal permeable. Grandes vasos mediastínicos de trayecto y calibre normal. Condensación de ambos lóbulos inferiores asociada a derrame pleural bilateral moderado, mayor a derecha. Algunos nódulos pulmonares bilaterales de hasta 5 mm. Nódulos pulmonares izquierdos de hasta 3 mm completamente calcificados, de aspecto benigno. No se observa linfonodos mediastínicos aumentados de tamaño. Corazón de tamaño normal. Ateromatosis mixta de la aorta. Línea venosa subclavia derecha en vena cava superior. Catéter de arteria pulmonar ingresado por vía subclavia izquierda, con extremo distal insinuándose en rama para el segmento basal anterior del lóbulo inferior. Tubo endotraqueal a aproximadamente 2 cm. de la carina. Sonda enteral con extremo distal en estomago
IMPRESIÓN: Condensación de ambos lobulos inferiores asociado a derrame pleural bilateral. Nódulos pulmonares bilaterales de aspecto indeterminado. Tubo endotraqueal en posición baja. Catéter de arteria pulmonar en rama intrapulmonar derecha.